Descripción de hallazgos:
Examen con buena opacificación de la arteria pulmonar y sus ramas. No se observan defectos de llene en el árbol arterial pulmonar compatibles con trombos. Tronco de la arteria pulmonar de 26 mm de diámetro. Cámaras cardiacas de tamaño conservado, con relación VD/VI < 1. Grandes vasos mediastínicos de calibre conservado. Severo derrame pleural izquierdo con densidad líquida, que determina atelectasia prácticamente total del pulmón izquierdo y leve desplazamiento de las estructuras mediastínicas a derecha. En relación al parénquima pulmonar colapsado del lóbulo inferior izquierdo se identifica un área de aspecto masiforme, mal definida y heterogénea, con menor realce, que mide aproximadamente 53 x 35 mm en sus diámetros axiales mayores y que puede corresponder a la lesión neoplásica ya conocida. En el pulmón derecho se observan numerosos nódulos pulmonares sólidos de hasta 7 mm, leve enfisema paraseptal que predomina en lóbulo superior. Numerosas adenopatías mediastínicas prevasculares, paratraqueales bilaterales superiores e inferiores, paraaórticas, subaórticas, subcarinales e hiliares bilaterales, estas últimas últimas miden hasta 29 mm. Conglomerado adenopático subcarinal de hasta 53 mm. Numerosas adenopatías cervicales bajas izquierdas. No se observa derrame pericárdico ni derrame pleural derecho significativo. Tráquea y en árbol bronquial derecho permeables. Aparente amputación del bronquio para el lóbulo inferior izquierdo por la masa antes descrita. No se identifican lesiones infiltrativas evidentes en el esqueleto torácico. En segmentos visibles del abdomen se observan signos de daño hepático crónico y lesiones corticales renales bilaterales con densidad de aguda, que posiblemente correspondan a quistes.

Impresión diagnóstica:
Examen sin evidencias de tromboembolismo pulmonar. Condensación de aspecto masiforme en relación al lóbulo inferior izquierdo y que posiblemente correspondan al primario conocido. Asocia la presencia de nódulos pulmonares y numerosas adenopatías -conglomerado adenopático en mediasrtino, hiliares bilaterales y cervicales inferiores. Severo derrame pleural izquierdo, con atelectasia prácticamente completa del pulmón ipsilateral.